TC de tórax

Descripción de hallazgos:
Árbol traqueo bronquial principal permeable. No se observa condensación. El nódulo pulmonar de 4 mm en lóbulo inferior izquierdo no presenta cambios (imagen 63), no se observan otros nódulos. Superficies pleurales y pericárdicas sin alteraciones, sin derrames. Corazón de tamaño normal. Grandes vasos mediastínicos de trayecto y calibre normal, con algunas placas de ateroma calcificadas parietales aórticas. Se identifica reservorio de quimioterapia con catéter venoso subclavio izquierdo con extremo distal en vena cava superior. No se observan linfonodos mediastínicos ni hiliares mayores a 10 mm. Lesión lítica en arco posterior de 4ª costilla derecha con mayor esclerosis que en estudio anterior. Lesiones en cuerpo vertebral de T9 y L1, sin cambios. Otras lesiones muy pequeñas tampoco presentan variaciones. Fractura costal derecha consolidada.

Impresión:
Pequeño nódulo pulmonar izquierdo de naturaleza indeterminada, sin cambios. Lesiones líticas óseas sin cambios significativos. Ateromatosis aórtica.